Descripción de hallazgos:
Raíz aórtica de morfología tricúspide. El diámetro de la raíz aórtica son: Anillo 25 Senos 25 Densas tubular 27. Aorta ascendente tubular y 37. Arco aórtico de calibre normal, con origen conjunto para la innominada y carótida izquierda. Oclusión de la subclavia izquierda en su origen con buena representación del trayecto distal gracias a puente carotídeo subclavio amplio permeable. Endoprótesis de aorta torácica desde el arco trasverso a del tercio medio de la aorta descendente, bien expandido, con elementos indemnes. Su sello proximal es adecuado y sus dos tercios proximales en el lumen expandido no presenta flujo, sin embargo el sello distal presenta aposición incompleta a la pared, permite flujo periprotésico, y el lumen de la aorta a este nivel alcanza un diámetro de 45 mm. El cual no ha variado significativamente respecto a estudio previo. Disección residual que compromete aorta descendente torácica distal y abdominal, a nivel de la unión toracoabdominal el diámetro de la aorta es de 37 mm,, al igual que en control previo. Las arterias coronarias de origen convencional, con ateromatosis leve no obstructiva. Arteria pulmonar de calibre normal.

Impresión diagnóstica:
Endoprótesis de la aorta torácica, bien expandido, con flujo periprotésico en su extremo distal. Los diámetros de la aorta torácica no han variado respecto a control previo. Puente carótido subclavio izquierdo permeable.